TC de tórax
Descripción de hallazgos: Árbol traqueobronquial principal permeable. Banda atelectásica en la língula. Parénquima pulmonar sin imágenes de condensación. Nódulo con extensa calcificación calcificación en “popcorn” de 21 mm en el segmento anteromedial del LII de aspecto benigno. Nódulo en vidrio esmerilado de 2 mm el segmento basal lateral del LID (Imagen 278). Superficies pleurales y pericardio sin alteraciones. Corazón de tamaño normal. Grandes vasos mediastínicos de trayecto y calibre normales. No se observa linfonodos mediastínicos aumentados de tamaño. Linfonodos calcificados hiliar izquierdo, paratraqueal inferior izquierdo, paratraqueal superior derecho, subcarinal y paraesofágico. Sin lesiones óseas traumáticas ni destructivas.
Impresión: Estudio sin evidencias de diseminación torácica. Nódulo pulmonar calcificado basal izquierda de aspecto benigno.